Tomografía computada de tórax
Antecedentes clínicos: Control cáncer cérvico-uterino IV. Se compara con exámenes de agosto de 2018.
Hallazgos: Vía aérea principal permeable. No se observa focos de condensación. Pequeños nodulillos pulmonares menores de 5 mm periféricos en el lóbulo inferior derecho, estables. No se observa nuevos nódulos. Superficie pleural lisa, sin derrame. Grandes vasos mediastínicos permeables y de calibre normal. Reservorio subcutáneo pectoral derecho con extremo distal de catéter en aurícula derecha. Corazón de tamaño normal. No se observa derrame pericárdico. Aumento difuso de tamaño la glándula tiroides. Escaso tejido tímico en mediastino anterior, posiblemente por hiperplasia. No se observa adenopatías. Esqueleto torácico sin lesiones infiltrativas o traumáticas.
Impresión: Pequeños nódulos pulmonares sin cambios. Bocio difuso.